TOMOGRAFÍA COMPUTADA DE TÓRAX

ANTECEDENTES CLÍNICOS:
Control de nódulos pulmonares, se cuenta con informe de tomografía de 2014.

HALLAZGOS:
Vía aérea principal permeable, algunas secreciones pequeñas en el lumen de la tráquea. No se observa focos de condensación. Persiste la opacidad nodular alargada sólida periférica en el segmento apical del lóbulo superior derecho, mide 8 mm (previo 7 mm), con una fina prolongación hacia la superficie pleural, sin variaciones significativas. Varios nódulos bilaterales de distribución aleatoria, no mayores de 4 mm, todos calcificados, benignos, también descritos en informe previo. Escasa densidades micronodulares mal definidas periféricas en los lóbulos superiores, con aspecto de bronquiolitis respiratoria en relación con hábito tabáquico. No se observa derrame pleural. Superficie pleural lisa. Grandes vasos mediastínicos de calibre normal. Corazón de tamaño normal, no se observa derrame pericárdico. Linfonodos mediastínicos e hiliares de tamaño normal. Esqueleto torácico sin lesiones destructivas. Pequeño nódulo hepático hipodenso de aspecto quístico, de 8 mm en el segmento II.

IMPRESIÓN DIAGNÓSTICA:
Opacidad nodular focal del lóbulo superior derecho, estable.